INFORME DE TC DE TÓRAX
HALLAZGOS: Examen limitado por artefacto de movimiento y estudio en espiración. Tráquea y bronquios principales permeables, con contenido hipodenso en el lumen de la tráquea. Foco de condensación en el segmento apical del lóbulo superior derecho. Algunas opacidades de relleno alveolar en la periferia del lóbulo superior derecho y língula. Atelectasias subgmentarias en lóbulo medio y lóbulos inferiores. No se observa derrame pleural ni neumotórax. Grandes vasos mediastínicos de trayecto y calibre normales, con placas de ateroma calcificadas parietales aórticas y en troncos supraaórticos. Corazón aumentado de tamaño, con crecimiento de las aurículas. Calcificaciones en arterias coronarias y en plano valvular aórtico. Linfonodos cervicales inferiores, paratraqueales superiores derechos e inferiores bilaterales, subaórticos e hiliares derechos de hasta 13 mm. Nódulos hipodensos tiroideos derechos de 5 mm. Pequeña hernia hiatal por deslizamiento. Imagen hipodensa focal esplénica de 8 mm. Disminución de altura del cuerpo vertebral L1.
IMPRESIÓN: Foco de condensación en el lóbulo superior derecho compatible con neumonia. Pequeñas opacidades de relleno alveolar en el lóbulo superior derecho y língula. Adenopatías cervicales inferiores, mediastínicas e hiliares derechas. Ateromatosis cálcica aórtica, de troncos supraaórticos y arterias coronarias. Cardiomegalia, con crecimiento biauricular. Lesión focal esplénica de naturaleza indeterminada. Pequeña hernia hiatal por deslizamiento. Nódulos tiroideos derechos.